TC de tórax

Hallazgos:
Corazón y vasos del mediastino de calibre y trayecto conservados. No hay derrame pleural, ni pericárdico. Persisten ganglios supraclaviculares de hasta 9 mm sin cambios. Persisten también los linfonodos retrocrurales de hasta 5 mm sin cambios. No observo nuevas adenopatías. En el parénquima pulmonar no se demostró nódulos, o masas sospechosos. Tráquea y vía aérea central permeables. No hay derrame pleural ni derrame pericárdico. No observo lesiones óseas destructivas en el esqueleto torácico. Reservorio subcutáneo en pared torácica superior izquierda con extremo distal del catéter en vena cava superior.

Impresión:
Ganglios aumentados de tamaño en ubicacion supraclavicular, y retrocrural, sin cambios significativos.